DESCRIPCIÓN DE HALLAZGOS:
Tráquea de calibre conservado. Moderado-severo enfisema pulmonar centro lobulillar y paraseptal mayor en los lóbulos superiores. Ocupando gran parte del lóbulo superior izquierdo se observa una masa heterogénea sin uso de contraste endovenoso, de aspecto neoplásico, que mide 9,5 x 9,1 cm en el eje axial, lobulada, con algunas calcificaciones en su espesor, que invade el tejido adiposo del mediastino y parte de la pared anterior del tórax. Esta lesión impresiona extenderse hacia las arterias para el lóbulo inferior izquierdo y no es posible definir la estructura de la vena del lóbulo superior izquierdo que se confunde con la lesión. Ocluye el bronquio para el segmento anterior del lóbulo superior izquierdo y produce estenosis significativa del bronquio para el segmento ápico-posterior. En el lóbulo inferior izquierdo se observan al menos cuatro formaciones nodulares, la mayor de ellas en el segmento basal posterior que mide 5,1 x 3 cm con amplio contacto con la región paravertebral. No se observa derrame pleural. Neumotórax izquierdo que se estima en un 15% aproximadamente. Grandes vasos de calibre normal. Ateroesclerosis aórtica y coronaria. Corazón de tamaño normal. Leve cantidad de líquido pericárdico. Adenopatías mediastínicas paraaórticas y paratraqueales, la mayor de ellas de 3,2 cm, esta última impresiona corresponder a un conglomerado de adenopatías paraaórticas. No se identifican lesiones óseas.

IMPRESIÓN:
Masa de aspecto neoplásico en el lóbulo superior izquierdo con invasión mediastínica, de la pared torácica y posiblemente hiliar vascular. Nódulos en el lóbulo inferior izquierdo y masa paravertebral de aspecto metastásico. Adenopatías mediastínicas metastásicas. Severo enfisema pulmonar. Ateroesclerosis aórtica y coronaria. Neumotórax izquierdo.